Informe de TC de tórax
Hallazgos: Árbol traqueo-bronquial principal permeable. Pulmones sin imágenes de condensación. Persisten los nódulos pulmonares sin cambios significativos, los de mayor tamaño en el segmento lateral del LM, mide 11 mm (imagen 101) y segmento basal anteromedial del LII mide 11 mm (imagen 230). Progresión del compromiso neoplásico de la pleura derecha, con leve aumento del componente sólido nodular en la pleura diafragmática y mayor tamaño de los lóculos con contenido líquido, determinan disminución de calibre de los bronquios para el lóbulo medio e inferior, con atelectasias parciales en estos niveles desplazando las estructuras del mediastino, comprimiendo las venas cava superior e inferior, colapsando la inferior, las aurículas y el esófago. No se observa derrame pleural izquierdo. Corazón de tamaño normal. No se observa derrame pericárdico. No se observa linfonodos mediastínicos aumentados de tamaño. Esqueleto torácico sin lesiones óseas traumáticas ni infiltrativas evidentes. Catéter con reservorio en región pectoral derecha con extremo distal en vena cava superior. Filtro en vena cava inferior.
Impresión diagnóstica: Progresión del compromiso metastásico pleural derecho.